TC de tórax
Hallazgos: Las masas del hemitórax izquierdo han aumentado significativamente de tamaño, la anterior invade la pared, mide 7 cm aprox. La inferior basal mide 10,3 cm aprox. en este control. Importante derrame pleural izquierdo que junto con las masas cubre casi todo el hemitórax izquierdo. Atelectasia del lóbulo superior e inferior izquierdo con escasa aireación solo en la región superior. Desviación del mediastino del lado contralateral. Cambios cicatriciales en el hemitórax derecho, sin variaciones al comparar con estudio previo. Corazón y grandes vasos sin variaciones.